Tomografía computada de tórax
Descripción de hallazgos: Vía aérea principal permeable. No se observa focos de condensación ni nódulos pulmonares sospechosos. No se identifica derrame pleural. Superficie pleural lisa. Grandes vasos mediastínicos permeables y de calibre normal. Corazón de tamaño normal, no se observa derrame pericárdico. Linfonodos mediastínicos de tamaño normal. Hemangioma del cuerpo vertebral T4. Foco esclerótico en el arco posterior de la 11ª costilla derecha, con aspecto de foco de enostosis. No se observa lesiones óseas de aspecto agresivo.
Impresión: Sin hallazgos patológicos.